Descripción de hallazgos:
Las lesiones cicatriciales visibles en ambos pulmones, especialmente a derecha no presentan variaciones. No han aparecido focos de condensación ni otras imágenes nodulares en el parénquima. Bronquiectasias en el lóbulo medio y en el lóbulo inferior derecho y patrón en mosaico del parénquima pulmonar sugerente de bronquiolitis constrictiva, sin cambios. Grandes vasos de configuración y calibre normal. Ateromatosis aórtica. Corazón de tamaño normal. No se observan linfonodos hiliares o mediastínicos aumentados de tamaño.

Impresión:
Enfermedad de Wegener. No se observan signos de recidiva actual. Bronquiectasias en el lóbulo medio y lóbulo inferior derecho.